TC de tórax

Descripción de hallazgos:
Árbol traqueo-bronquial principal permeable. Severo enfisema bilateral centrolobulillar y paraseptal, con bulas, algunas han aumentado de tamaño, la mayor de ellas se ubica en el segmento anterior del lóbulo superior izquierdo de hasta 62 mm. Patrón intersticial bilateral caracterizado por bronquiectasias y bronquiolectasias por tracción y algunos focos de panalización, de predominio periférico, que no ha variado significativamente respecto a examen previo. Atelectasias de aspecto cicatricial en los segmentos apicales y granulomas calcificados con leve retracción pleural, de aspecto secuelar. No se observa focos de condensación. No se observa nódulos pulmonares sospechosos. Pequeños nódulos calcificados periféricos en los lóbulos inferiores, inespecíficos. No se observa derrame pleural. Mínimo neumotórax derecho. Tubo de drenaje pleural con extremo distal en la región apical del espacio pleural derecho. Mínimo enfisema de partes blandas en relación al puno de ingreso del tubo. Corazón de tamaño normal, pericardio fino. Calcificaciones coronarias. Grandes vasos mediastínicos de trayecto y calibre normales, placas de ateroma en aorta descendente y en el origen del tronco celiaco y arteria renal izquierda. Dilatación de arterias bronquiales hasta 3 mm. No se observan linfonodos mediastínicos aumentados de tamaño, linfonodos hiliares derechos calcificados. Esqueleto torácico sin lesiones traumáticas ni infiltrativas. Pequeño nódulo hipodenso en lóbulo tiroideo derecho . Imágenes hipodensas hepáticas de aspecto quístico, la mayor de 8 mm en el segmento VI. Leve dilatación de la vía biliar hasta 7 mm en el colédoco. En el riñón derecho se observa un quiste exofitico de aspecto simple. Hernia diafragmática posterior derecha con contenido adiposo.

Impresión:
Mínimo neumotórax derecho. Enfisema pulmonar asociado a fibrosis. Dilatación de arterias bronquiales. Ateromatosis aortica y de ramas principales